HALLAZGOS: Árbol tráqueo-bronquial principal permeable. Los nódulos pulmonares han disminuido de tamaño, por ejemplo, el nódulo del segmento basal lateral mide 32 mm (medía 40 mm), el nódulo del segmento superior del lóbulo inferior izquierdo mide 26 mm (medía 38 mm), el nódulo de la región basal izquierda mide 27 mm (medía 30 mm). Persisten algunos nódulos cavitados. Superficies pleurales y pericardio sin alteraciones. Corazón de tamaño normal. Grandes vasos mediastínicos de calibre conservado. Placas ateromatosas complejas aórticas. Aterosclerosis coronaria. No se observa linfonodos mediastínicos aumentados de tamaño. Nódulo tiroideo izquierdo. No se observa lesiones óseas infiltrativas evidentes. Catéter de reservorio en zona pectoral derecha, con su extremo en la vena cava superior.
IMPRESIÓN DIAGNÓSTICA: Disminución de tamaño de nódulos pulmonares. Ateromatosis aorto-coronaria. Nódulo tiroideo izquierdo.